TC de tórax
Antecedentes clínicos: Falla respiratoria aguda, neumonía versus atelectasia. Se cuenta con radiografía contemporánea y tomografía del 19-07-19.
Impresión: Árbol traqueobronquial principal permeable. Han aparecido múltiples focos de condensación periféricos y peribroncovasculares, de predominio izquierdo, en donde compromete todos los lóbulos, con foco de mayor extensión en el segmento apicoposterior del LS. Persiste atelectasia - condensación completa del lóbulo inferior derecho. Extenso derrame pleural derecho, de mayor cuantía, con densidad líquida, loculado hacia superior y en la cisura mayor. Se ha resuelto el neumotórax derecho. Grandes vasos mediastínicos de trayecto y calibre habitual. Corazón de tamaño normal, sin derrame pericárdico. Adenopatía paratraqueal inferior derecha de 11 mm. Drenaje pleural derecho con extremo distal en receso costofrénico lateral. Catéter venoso subclavio izquierdo con extremo distal en unión cavo atrial. No se observa lesiones óseas de aspecto agresivo. Impresión: Condensaciones multifocales, de probable origen infeccioso. Extenso derrame pleural derecho, de mayor cuantía, loculado. Adenopatía paratraqueal inferior derecha. Resto del estudio sin cambios.